ANTECEDENTES: CA testicular en control.
DESCRIPCIÓN DE HALLAZGOS: Tráquea bronquios principales permeables. Estructuras vasculares mediastínicas de trayecto y calibre normales. No se observa linfonodos mediastínicos aumentados de tamaño. Corazón de tamaño normal. Pericardio fino. Pequeño nódulo pulmonar 2 mm de diámetro en el segmento posterior de lóbulo superior derecho, sin cambios. Pequeño nódulo de 3 mm en el lóbulo inferior izquierdo, sin cambios con respecto a examen previo del año 2014.
IMPRESIÓN: Pequeños nódulos pulmonares estables en tamaño, el del lóbulo inferior izquierdo con criterio de benignidad (sin cambios en mas de dos años).